Tomografía computada de tórax

Descripción de hallazgos:
Bronquio principal izquierdo con dos imágenes luminales hipodensas de hasta 5 mm que pueden corresponder a secreciones adheridas. Tráquea y resto de bronquios principales permeables. En el segmento basal antero medial del lóbulo inferior izquierdo se identifica un foco alargado de relleno alveolar con broncograma aéreo de hasta 42 mm de extensión, que contacta la pleura del mediastino posterior y pleura diafragmática. Algunas bandas parenquimatosas y atelectasias subsegmenterias en língula y ambos lóbulos inferiores. Nódulos de hasta 3 mm en el lóbulo superior izquierdo (imágenes 131 y 132). Pleura y pericardio sin alteraciones. Corazón aumentado de tamaño. Grandes vasos mediastínicos de trayecto normal. Aorta ascendente mide 38 mm y la descendente mide 36 mm de calibre. Leve dilatación fusiforme del arco aórtico de hasta 41 mm. Ateromatosis aorto coronaria. Arteria pulmonar y sus ramas aumentadas de calibre, el tronco de la arteria pulmonar mide 40 mm. Linfonodos pericardiofrénicos de hasta 6 mm. No se observa linfonodos mediastínicos ni hiliares mayores a 10 mm. Esqueleto torácico sin lesiones óseas destructivas. Tiroides aumentada de tamaño, con extensión al mediastino superior. Litiasis calcificadas en el interior de la vesícula biliar. En riñón derecho se identifica imagen redondeada hipodensa de 26 mm.

Impresión:
Condensación pulmonar del lóbulo inferior izquierdo, posiblemente de naturaleza inflamatoria - infecciosa. Se sugiere controlar. Pequeños nódulos pulmonares, de naturaleza indeterminada. Leve dilatación aneurismática fusiforme del arco aórtico. Ateromatosis aorto coronaria. Signos de hipertensión pulmonar. Bocio. Colelitiasis. Imagen renal derecha de posible de naturaleza quística.